Informe de TC de tórax

Descripción de hallazgos:
Árbol tráqueo bronquial principal permeable. No se observa imágenes de condensación ni nódulos sospechosos. Superficies pleurales y pericardio sin alteraciones. Corazón de tamaño normal. Grandes vasos mediastínicos de calibre y trayecto normales. Reservorio de quimioterapia en el plano subcutáneo de la región infraclavicular izquierda con catéter cuyo extremo distal se ubica en aurícula derecha. No se identifica linfonodos mediastínicos aumentados de tamaño. Esqueleto torácico sin evidencias de lesiones traumáticas ni destructivas.

Impresión:
Sin evidencias de diseminación secundaria.